TC de tórax

Hallazgos:
Árbol tráqueo-bronquial principal derecho permeable. Obliteración del bronquio de LII. Grandes vasos mediastínicos de trayecto y calibre normal. Calcificaciones aórticas Enfisema pulmonar centrolobulillar Opacidades lineales basales derechas con áreas de panalización compatibles con fibrosis. Múltiples nódulos en campo pulmonar derecho los mayores de 10 mm en segmento superior y basal posterior de LID. Los nódulos son más evidentes en este estudio y los visibles previamente han aumentado de tamaño. Atelectasia completa del LII, con masa heterogénea mal definida con calcificaciones puntiformes de 5.1 x 3.5 cm aproximadamente , asociado engrosamiento pleural nodular y extenso derrame pleural loculado. El derrame ha disminuido al comparar con estudio anterior. Calcificaciones pleurales secundarias a pleurodesis Llinfonodos mediastínicos aumentados de tamaño en región paratraqueal derecha, subcarinal y, paraaortica de hasta 28 mm. Leve derrame pericárdico. Adenopatía cervical baja derecha de 15 mm Adenopatía hiliar derecha de 21 mm. Adenopatía en el ligamento gastrohepático. Corazón de tamaño normal. Vía venosa en vena cava superior.

Impresión:
Atelectasia obstructiva del LII con masa pulmonar concordante con el antecedente de neoplasia. Metástasis pleurales izquierdas. Derrame pleural loculado con cambios secundarios a pleurodesis. Metástasis pulmonares derechas. Enfisema pulmonar Fibrosis pulmonar basal derecha. Ateromatosis aórtica.